TC de tórax

Hallazgos:
Árbol traqueo-bronquial principal permeable. Pequeños nódulos (4) en pulmón derecho menores de 3 mm de diámetro (imágenes 109, 143, 161, 164) indeterminados. No se observan focos de condensación. Bandas atelectásicas posteriores en ambos lóbulos inferiores. Pericardio fino, sin alteraciones. No se observa derrame pleural. Corazón de tamaño normal. Grandes vasos mediastínicos de calibre y trayectos conservados. Como variante anatómica una arteria vertebral izquierda nace del arco aórtico. Placas ateromatosas hipodensas en el arco aórtico. No se identifican linfonodos mediastínicos mayores a 10 mm. Pequeños linfonodos en cadena de la arteria mamaria interna derecha de hasta 4 mm. Esqueleto torácico sin lesiones infiltrativas evidentes. Glándula tiroides de aspecto heterogéneo, con nódulos tiroideos, el mayor de 15 mm de diámetro y con calcificaciones. Estómago parcialmente visualizado en este estudio, observando un área de engrosamiento parietal gástrico que contacta e infiltra el lóbulo hepático izquierdo. Asocia adenopatías en hilio hepático y gástrico del hasta 16mm. Lesión esplénica parcialmente visualizada, con densidad de partes blandas.

Impresión:
Nódulos en pulmón derecho, indeterminados. Pequeñas adenopatías en cadena mamaria interna derecha. Ateromatosis aórtica. Bocio multinodular, que se sugiere evaluar con ecografía. Engrosamiento parietal gástrico de aspecto neoplásico, con signos de infiltración hepática y adenopatías adyacentes. Lesión esplénica de naturaleza indeterminada.